TC de tórax

Antecedentes clínicos de síndrome consuntivo. Hallazgos. Tráquea y bronquios de calibre normal, permeables. Enfisema centrolobulillar y paraseptal bilateral leve. No se identifica áreas de condensación. Focos de vidrio esmerilado en segmentos superior del lóbulo inferior derecho y lóbulos superiores, en relación a áreas de enfisema. Nódulos calcificados bilaterales benignos. Nódulos sólidos no calcificados de 4 mm en segmento anterior del lóbulo superior derecho (imagen 90) y de 5 mm en segmento lingular superior (imagen 137) y segmento basal lateral del lóbulo inferior derecho (178). No hay evidencias de derrame pleural. Corazón de tamaño normal. Fina calcificación en el anillo mitral. Arteria pulmonar y aorta de calibre normal. No se identifica adenopatías en mediastino. No se observa lesiones óseas.

Impresión diagnóstica:
Enfisema pulmonar. Focos de vidrio esmerilado bilaterales, inespecíficos. Pequeños nódulos pulmonares bilaterales, de naturaleza indeterminada.